Tomografía computada de tórax
Hallazgos: Árbol traqueo-bronquial principal permeable. Nódulo sólido espiculado de 25 x 15 mm en segmento apicoposterior del lóbulo superior izquierdo, con retracción del parénquima adyacente y broncograma aéreo periférico en su periferia, que contacta la pleura en su aspecto laterosuperior. Atelectasias subsegmentarias de los segmentos basales de ambos lóbulos inferiores. No se identifica derrame pleural. Adenopatías mediastínicas y sin y contralaterales, la mayor de ellas de 18 mm paratraqueal derecha. También se observan adenopatías cervicales inferiores, la mayor tamaño a derecha de 16 mm en el eje menor. Corazón de tamaño normal. Pericardio sin alteraciones. Grandes vasos mediastínicos de trayecto y calibre normal. Calcificaciones parietales aisladas del arco y vasos supraaórticos. Estenosis moderada en el origen de la carótida interna izquierda. Esqueleto torácico sin lesiones de aspecto agresivo.
Impresión: Nódulo sólido del segmento apicoposterior del lóbulo superior izquierdo, de aspecto neoplásico. Adenopatías mediastínicas y cervicales inferiores, de aspecto secundario.